Informe de TC de tórax
Hallazgos: Árbol traqueo-bronquial principal permeable. No se observan focos de condensación ni nódulos sospechosos. Pequeños nódulo parcialmente calcificado apical derecho y otros subpleurales calcificados apical izquierdo y basal derecho. Pericardio sin alteraciones. No se observa derrame pleural. Corazón de tamaño normal. Grandes vasos mediastínicos de calibre y trayecto conservado. Reservorio de quimioterapia pectoral derecho con extremo distal en vena cava superior. Pequeñas adenopatías en relación al ligamento pulmonar, en situación paraaórtica derecha y retrocrurales de hasta 9 mm. Elementos de fijación en columna lumbar. Múltiples lesiones osteolíticas en el esqueleto torácico, las más evidentes en cuerpos vertebrales y elementos posteriores de la columna dorsolumbar y cervical baja visibles, en esternón y húmero derecho. Secuela de fractura en el séptimo arco costal posterior izquierdo.
Impresión diagnóstica: Pequeñas adenopatías en ligamento pulmonar y retrocrurales. Múltiples lesiones osteolíticas en esqueleto torácico, compatibles con diagnóstico de base.